Tomografía computada de tórax
Hallazgos: Tráquea y bronquios principales permeables. Engrosamiento difuso de paredes bronquiales en ambos pulmones. En el parénquima se visualiza engrosamiento difuso de septos interlobulillares, más destacada en el pulmón derecho. Aumento de densidad en vidrio esmerilado en ambos pulmones en la región más inferior, en especial en el segmento lateral del lóbulo inferior derecho. Pequeño foco de condensación subpleural en el segmento superior del lóbulo inferior derecho. En la región central también del lado derecho se observan opacidades nodulares, la mayor de ellas de 7 mm., de aspecto tomográfico inespecífico. Grandes vasos de configuración normal. Aumento de tamaño del tronco de la arteria pulmonar compatible con hipertensión. Aumento de tamaño del corazón, especialmente la aurícula izquierda. Calcificación valvular mitral. Linfonodos mediastínicos dentro de rangos normales.
Impresión: Hallazgos compatibles con edema pulmonar. Pequeño foco de condensación y aumento de densidad en vidrio esmerilado en el lóbulo inferior que puede corresponder a edema alveolar o un foco infeccioso concomitante. Corazón aumentado de tamaño principalmente a expensas de la aurícula izquierda. Signos tomográficos de hipertensión pulmonar. Opacidades nodulares derechas que pudieran ser secundarias al edema descrito.